Tomografía computada de tórax

Descripción de hallazgos:
Árbol tráqueo-bronquial principal permeable. Pulmones sin imágenes de condensación ni nódulos sospechosos. Tenues opacidades lineales en el aspecto posterior de ambos lóbulos inferiores, posiblemente por hipoventilación Grandes vasos mediastínicos de trayecto y calibre normal. No se identifican placas calcificadas en aorta ascendente. Pericardio sin alteraciones. Distancia mínima VD - aspecto posterior del esternón de 18 mm. Corazón de tamaño normal. Calcificaciones en vasos coronarios. No se observa derrame pleural. No se identifica linfonodos mediastínicos aumentados de tamaño. Esqueleto torácico sin lesiones de aspecto destructivo ni infiltrativo evidentes.

Impresión:
Ateromatosis coronaria.